Informe de TC de tórax
Descripción de hallazgos: Tráquea y bronquios principales permeables. No se observan focos de condensación ni nódulos de carácter sospechoso. Engrosamiento septal liso y del intersticio axial leve en las bases. Derrame pleural bilateral y pericárdico leves. Grandes vasos mediastínicos permeables de calibre conservado. Catéter venoso central yugular derecho, con extremo distal localizado en vena cava superior. No se identifican linfonodos mediastínicos ni hiliares aumentados de tamaño. Linfonodo axilar derecho de 10 mm redondeado, inespecífico. Linfonodo axilar izquierdo calcificado. No se observa lesiones óseas traumáticas ni infiltrativas.
Impresión: Derrame pleural bilateral y pericárdico leves. Leves signos de edema pulmonar.